TC de tórax

Hallazgos:
Leve disminución de tamaño de los focos de condensación peribroncovasculares, el resto del compromiso pulmonar no ha variado en extensión ni características. Se ha retirado el catéter central periférico derecho. Mínimo derrame pleural bilateral. Corazón y vasos del mediastino sin cambios. Leve disminución del engrosamiento parietal de la tráquea subglótica. El resto del examen sin cambios significativos.